TC DE TÓRAX

HALLAZGOS:
Examen técnicamente adecuado, con buena opacificación de la arteria pulmonar y sus ramas. No se observa defectos de llene en el árbol arterial pulmonar compatibles con trombos. Tronco de la arteria pulmonar de 24 mm de diámetro. Aumento de tamaño de la aurícula izquierda. Relación VD/VI < 1. Grandes vasos mediastínicos sin alteraciones. Placas parietales calcificadas en arco aórtico y la bifurcación del tronco arterial braquiocefálico. No se observa linfonodos mediastínicos aumentados de tamaño. Moderado derrame pleural bilateral, mayor a derecha. Pericardio sin alteraciones. Árbol traqueo-bronquial principal permeable. Focos de relleno alveolar y vidrio esmerilado confluentes en los lóbulos superiores, con mayor compromiso derecha. Tenue retículo y vidrio esmerilado periférico pulmonar bilateral. No se observa panal. Leve engrosamiento septal liso de los lóbulos superiores. Esqueleto torácico sin lesiones traumáticas ni infiltrativas evidentes.

IMPRESIÓN:
Examen sin evidencias de tromboembolismo pulmonar. Focos de relleno alveolar y vidrio esmerilado en lóbulos superiores, mayor a derecha, de aspecto inflamatorio. Algunos signos de edema pulmonar. Derrame pleural bilateral moderado. Signos de enfermedad pulmonar difusa. Ateromatosis cálcica aórtica y de vasos supraaórticos.